Tomografía computada de tórax

Antecedentes:
Ictericia obstructiva.

Descripción de hallazgos:
Tubo traqueal bien situado. Derrame pleural bilateral leve, sin signos de tabicación. Atelectasia pasiva del lóbulo inferior asociado al derrame. No se observa nódulos sospechosos o focos de condensación. Aorta torácica y arteria pulmonar de calibre conservado. Placas de calcio en la pared aórtica y arterias coronarias. Corazón de tamaño normal. No se observan adenopatías hiliares o mediastínicas. Estructura ósea sin lesiones destructivas o infiltrativas. Cambios degenerativos de columna dorsal.

Impresión diagnóstica:
Leve derrame pleural bilateral. Atelectasia pasiva de lóbulos inferiores. Aterosclerosis aórtica y coronaria.